TOMOGRAFÍA COMPUTADA DE TÓRAX

HALLAZGOS:
Tráquea y bronquios principales permeables. Se observa extensa opacidad en vidrio esmerilado de predominio basal y periférico, asociado a bronquiectasias y bronquiolectasias por tracción y opacidades reticulares periféricas. No se identifica condensación ni nódulos. Superficies pleurales lisas. Corazón de tamaño normal. Pericardio sin alteraciones. Grandes vasos mediastínicos de calibre conservado. El tronco de la arteria pulmonar mide 25 mm. Placa de ateroma calcificada en la aorta torácica, rama supraaóartica y arterias coronarias. No se visualiza linfonodos mediastínicos aumentados de tamaño. Persiste moderada dilatación del esófago torácico. En el segmento VII - VIII se identifica imagen hipodensa de 8 mm. Moderada dilatación de la vía biliar extrahepática, el colédoco mide 13 mm, sin un factor obstructivo evidente.

IMPRESIÓN:
Enfermedad pulmonar intersticial fibrosa secundaria a colagenopatía, sin cambios significativos al comparar con examen previo. Moderada dilatación del esófago torácico.